Informe de TC de tórax
Hallazgos: Se logra adecuado contraste de la arteria pulmonar y sus ramas, no identificando defectos de llene compatible con trombos. El tronco de la arteria pulmonar mide 29 mm. Aorta de calibre y trayecto normal. Calcificaciones parietales en arco aortico. Corazón de tamaño normal. Leve derrame pericardico. Árbol tráqueo-bronquial principal permeable. En el segmento posterior del lóbulo superior derecho persiste masa de contornos espiculados y con cavitaciones centrales, de similar tamaño que estudio anterior, mide 52 x 55 mm, con amplio contacto con la superficie pleural y compromiso de la pared costal adyacente con lesiones lìticas en el arco posterior de la tercera costilla y cuerpo de la escápula. Masa paravertebral derecha de 16 mm, compromete cortical lateral derecha de cuerpo D4, sin cambios Severo enfisema paraseptal y centroacinar . En este estudio se identifica leve derrame pleural derecho. Persisten linfonodo subcarinal e hiliares aumentados de tamaño. Gran hernia hiatal.
Impresión: Examen sin evidencia de tromboembolismo pulmonar actual. Neoplasia pulmonar del lóbulo superior derecho, con compromiso de la pared costal, sin cambios significativos respecto a estudio anterior. Leve derrame pleural derecho. Leve derrame pericardico. Extenso enfisema pulmonar. Gran hernia hiatal por deslizamiento.